Descripción de hallazgos:
Árbol traqueo-bronquial principal permeable, con escasas impactaciones mucosas en bronquio principal izquierdo. Bronquiectasias y bronquiolectasias por tracción en ambos lóbulos inferiores. Patrón reticular con gradiente ápico basal, de predominio los segmentos basales posteriores, con algunas áreas de panalización. Múltiples opacidades parcheadas con atenuación en vidrio esmerilado, de predominio subpleural y bibasal. No se identifica imágenes de condensación ni nódulos mayores de 4 mm. Superficies pleurales y pericardio sin alteraciones. Corazón de tamaño normal. Grandes vasos mediastínicos de trayecto y calibre normales. Múltiples adenopatías paratraqueales derechas e izquierdas, hiliares bilaterales y subcarinales de hasta 17 mm. Esqueleto torácico sin lesiones destructivas.

Impresión:
Enfermedad pulmonar intersticial fibrosante, posible UIP. Múltiples opacidades parcheadas con atenuación en vidrio esmerilado bilaterales, sin caracteres de especificidad. Pueden corresponder a sobreinfección, contenido hemático, entre otros. Múltiples adenopatías mediastínicas e hiliares bilaterales, de carácter indeterminado.